Informe de TC de tórax
Hallazgos: Traquea y bronquios permeables y de calibre normal. Enfisema pulmonar centrolobulillar. Condensación atelectásica de segmentos posteriores de los lóbulos inferiores. Tenues opacidades en vidrio esmerilado en el lóbulo superior izquierdo, inespecíficas. No se observan nódulos pulmonares destacados. Grandes vasos de configuración y calibre normal. Corazón de tamaño normal. Linfonodos mediastínicos normales. Vía venosa con extremo en vena cava superior.
Impresión: Leve condensación y atelectásia basal posterior bilateral. Enfisema pulmonar.